Hallazgos: Examen limitado por adquisición en espiración y artefacto de movimiento respiratorio. Oclusión parcial por secreciones del bronquio para la língula y lóbulo inferior izquierdo. Atelectasia del lóbulo inferior derecho, língula y lóbulo inferior izquierdo. No se observa imágenes de condensación ni nódulos. Derrame pleural bilateral de moderada cuantía, mayor a izquierda. Este último presenta engrosamiento liso y realce de las hojas pleurales, con algunos lóculos en el lóbulo superior. Pericardio también engrosado y con realce, presenta moderada cantidad de líquido, impresiona comunicado con el espacio pleural izquierdo en la región anterior y en su interior muestra algunas áreas de mayor densidad, de aspecto hemático residuales. Corazón de tamaño aumentado. No se observa trombos intracavitarios. Prótesis valvular aórtica y de la raíz aórtica. La aorta ascendente proximal actualmente mide 35 mm (previamente 52 mm). Extensas calcificaciones coronarias y signos de revascularización miocárdica. Aumento de la densidad del tejido adiposo del mediastino anterior, con líquido laminar y algunas burbujas de gas, sin delimitarse colecciones. Resto de los grandes vasos mediastínicos de trayecto y calibre normales. Ha aparecido linfonodo paraaórtico de 11 mm. Nódulo tiroideo izquierdo calcificado. Esqueleto torácico sin lesiones traumáticas ni infiltrativas evidentes. Suturas de esternotomía continuas, a nivel de la apófisis xifoides presenta una separación de los segmentos esternales de aproximadamente 8 mm.
Impresión: Derrame pleural bilateral moderado, a izquierda loculado y con caracteres de exudado. Signos de pericarditis inflamatoria. Atelectasia de lóbulos inferiores y língula, con ocupación bronquial por secreciones. Adenopatía paraaórtica. Ateromatosis coronaria.